INFORME DE TC DE TÓRAX

DESCRIPCIÓN DE HALLAZGOS:
Examen técnicamente adecuado, con suficiente opacificación de la arteria pulmonar y sus ramas principales. No se observan defectos de llene en la arteria pulmonar y en sus principales ramas. Grandes vasos mediastínicos de calibre y trayecto conservado. El tronco de la arteria pulmonar mide 22 mm. Corazón de tamaño normal. Superficies pleurales y pericárdicas sin alteraciones. Árbol traqueo-bronquial principal permeable. Pequeñas atelectasias lineales hacia los aspectos posteriores de ambas bases. No se observa un foco de condensación ni nódulos sospechosos. No se observan linfonodo mediastínicos mayo de 10 mm de diámetro menor. Esqueleto torácico sin lesiones traumáticas ni destructivas. Material de embolización de las ramas portales del lóbulo hepático derecho. Lesión de aspecto quístico de 15 mm en el segmento II, conocida.

IMPRESIÓN:
Examen sin evidencia de tromboembolismo pulmonar. Pequeñas atelectasias lineales hacia los aspectos posteriores de ambas bases.